Hallazgos:
Examen limitado por artefacto de movimiento y respiracion del paciente. Árbol traqueo-bronquial principal permeable. Imagem de bordes convexos en el bronquio fuente derecho que puede corresponder a secresion. Cambios post quirúrgicos de traqueostomía. Extensos focos de relleno alveolar en el LID, lobulo medio y en los segmentos basales del LII. Banda atelectásica en segmento apical del LSI de aspecto cicatricial. Leve derrame pericárdico. Corazón aumentado de tamaño. Grandes vasos mediastínicos de trayecto y calibre normales. El tronco de la arteria pulmonar mide hasta 34 mm de diámetro. Pequeñas placas de ateroma calcificadas en el arco aórtico, carótida común izquierda y arterias coronarias. No observo adenopatías mediastínicas. Imagen sugerente de hernia hiatal. Esqueleto torácico sin lesiones traumáticas ni infiltrativas evidentes.

Impresión:
Extensos focos de condensación de ambos lobulos inferiore y lobulo medio, de mayor tamaño a derecha. Imagen de bordes convexos en el bronquio fuente derecho que puede corresponder a secresión pero que se sugiere controlar post tratamiento Leve derrame pericárdico. Cardiomegalia. Dilatación del tronco de la arteria pulmonar sugerente de hipertensión pulmonar. Ateromatosis aórtica y de coronarias.